INFORME DE TC DE TÓRAX

DESCRIPCIÓN DE HALLAZGOS:
Examen con adecuada opacificación del tronco de la arteria pulmonar y sus ramas, sin identificarse defectos de llene compatibles con trombos. Vía aérea principal permeable. Focos de vidrio esmerilado y de relleno alveolar bilaterales, algunos de morfología redondeada, que comprometen todos los lóbulos pulmonares, de distribución predominantemente periférica y mayor compromiso de los lóbulos inferiores. No se observa derrame pleural ni neumotórax. Grandes vasos mediastínicos permeables, de calibre normal. Corazón de tamaño normal. No se observa derrame pericárdico. No se identifican adenopatías. No se aprecian lesiones óseas de carácter agresivo. Fracturas antiguas del aspecto posterior de la cuarta y quinta costillas derechas.

IMPRESIÓN:
Examen sin evidencia de tromboembolismo pulmonar. Neumonía multifocal, con patrón altamente sugerente de COVID-19.